Hallazgos: Árbol traqueo-bronquial principal permeable. Pulmones sin imágenes de condensación. Dos opacidades nodulares en vidrio esmerilado en el segmento apical del lóbulo superior derecho, miden 5 mm (imagen 74) y 6 mm (imagen 82), estables en tamaño. Dos nódulos sólidos, uno ubicado en el segmento lateral del lóbulo medio mide 4 mm (imagen 228) y el otro en el segmento basal posterior del lóbulo inferior derecho mide 5 mm (imagen 272), ambos de similar tamaño y morfología que en estudio previo. Opacidad focal quística en el segmento superior del lóbulo inferior izquierdo de 13 mm (imagen 179), sin cambios significativos de tamaño y morfología respecto a último scanner, presenta un pequeño nódulo parietal sólido de 3 mm, que sin embargo, no estaba presente en el primer examen de abril de 2017. Pequeño quiste pulmonar de 8 mm en el segmento basal anterior del lóbulo inferior derecho, sin variaciones. Superficies pleurales y pericardio sin alteraciones. Corazón de tamaño normal. Calcificaciones coronarias. Grandes vasos mediastínicos de trayecto y calibre normales. Placas de ateroma hipodensas aórticas. No se observa linfonodos mediastínicos aumentados de tamaño. No se visualiza lesiones óseas infiltrativas. Espondilosis dorsal. Cambios postquirúrgicos en pared torácica lateral derecha.
Impresión: Nódulos pulmonares derechos y opacidad focal quística izquierda, sin cambios significativos respecto a estudio previo. Ateromatosis aortocoronaria.